Informe de TC de tórax
Hallazgos: Cambios cicatriciales y bronquiectasias quísticas en el lóbulo superior derecho. Atelectasia cicatricial del segmento medial del lóbulo medio. Pequeño foco de relleno alveolar periférico en el segmento basal posterior derecho. Quiste del espacio aéreo periférico en la língula de 43 mm. No se observan nódulos pulmonares mayores a 3 mm. Superficies pleurales y pericardio sin alteraciones. En la bifurcación de la arteria pulmonar izquierda y en ambos segmentos basales de los lóbulos inferiores, se identifican defectos de llene del medio de contraste compatibles con trombos. Cámaras cardiacas de tamaño conservado, con relación VD/VI < 1 Tronco de la arteria pulmonar y aorta torácica de trayecto y calibre normal. Placas de ateroma en el cayado y aorta descendente. No se observan linfonodos mediastínicos aumentados de tamaño. Bocio multinodular con extensión intratorácica, especialmente a derecha que tiene el aspecto de una masa que alcanza el nivel del aspecto inferior del cuerpo vertebral T4, mide 53 x 69 x 80mm en sus ejes transverso, anteroposterior y longitudinal respectivamente. Se ubica lateral y posterior a la tráquea, desplaza los vasos supraaórticos derechos, sin signos de infiltración. Su estructura es heterogénea con áreas hipodensas, calcificaciones. Además se observan otros nódulos más pequeños, algunos calcificados en su periferia. La tráquea está desplazada a izquierda y levemente disminuida de calibre. Esqueleto torácico sin lesiones traumáticas ni infiltrativas.
Impresión diagnóstica: Signos de tromboembolismo pulmonar al menos subagudo bilateral, sin signos de sobrecarga derecha. Pequeño foco de relleno alveolar basal derecho, que puede corresponder a un infarto pulmonar y eventualmente un foco inflamatorio. Bocio multinodular y masa tiroidea derecha con extensión intratorácica. Bronquiectasias y cambios cicatriciales en el lóbulo superior derecho.